HALLAZGOS:
Árbol traqueo-bronquial principal permeable. Pequeño traqueocele postero lateral derecho. No se observa neumotórax ni derrame pleural. No se observa focos de condensación. Grandes vasos mediastínicos de trayecto y calibre conservados. No se observa linfonodos mediastínicos mayores a 10 mm. Corazón de tamaño normal. No se observa lesiones oseas traumáticas ni destructivas en esqueleto torácico.